TC de tórax
Hallazgos: Los nodulos en vidrio esmerilado del segmento superior del lóbulo inferior derecho y del segmento lateral del lóbulo medio, se encuentran sin cambios. Existe otro nódulo en vidrio esmerilado de 7 mm. en el segmento ápico posterior del lóbulo superior izquierdo que se encuentra de similares características que en estudio previo. No se observa derrame pleural ni neumotórax. Aorta torácica, arteria pulmonar de calibre conservado. No se observan adenopatías mediastínicas. Corazón de tamaño normal sin derrame pericárdico.
Impresión: Nódulos pulmonares subsolidos bilaterales de naturaleza indeterminada, sin cambios en su tamaño desde junio de este año.